Tomografía computada de tórax
Descripción de hallazgos: Árbol traqueobronquial principal permeable. Focos de condensación y algunas opacidades en vidrio esmerilado periféricos bilaterales, que predominan en los segmentos superiores y basales posteriores de ambos lóbulos inferiores. No se observan nódulos sospechosos. Superficies pleurales y pericardio sin alteraciones. No se observa derrame pleural. Corazón de tamaño normal. Grandes vasos mediastínicos de trayecto calibre normal. No se observan linfonodos mediastínicos aumentados de tamaño. Esqueleto óseo torácico sin lesiones de aspecto agresivo. En las porciones visibles del abdomen se identifica esteatosis hepática y una masa suprarrenal izquierda de 47 mm, con gruesas calcificaciones en su centro.
Impresión: Focos de condensación y vidrio esmerilado bilaterales, altamente sugerentes de neumopatía por COVID 19. Esteatosis hepática. Masa suprarrenal izquierda, de naturaleza indeterminada.